TC DE TÓRAX
HALLAZGOS: Árbol traqueo-bronquial principal permeable. Pulmones sin imágenes de condensación. Pequeño nódulo ovalado de 4mm en el segmento superior del lóbulo inferior derecho (imagen 76). Bandas atelectásicas segmentarias en el lóbulo medio y en el lóbulo inferior izquierdo. Superficies pleurales y pericardio sin alteraciones. Aumento de tamaño de la aurícula izquierda. Grandes vasos mediastínicos de trayecto y calibre normales. Placas de ateroma calcificadas aórticas. No se observan linfonodos mediastínicos aumentados de tamaño. Esqueleto torácico sin lesiones destructivas. Pequeño nódulo hipodenso tiroideo izquierdo de 6 mm.
IMPRESIÓN DIAGNÓSTICA: Pequeño nódulo pulmonar del lóbulo inferior derecho de naturaleza indeterminada. Ateromatosis cálcica del arco aortico y aorta descendente.